Tomografía computada de tórax
Hallazgos: Tráquea y bronquios principales de calibre normal, permeables. Escasas secreciones traqueales y en bronquio fuente derecho. No se observan imágenes de condensación. Se han agregado atelectasias en ambos lóbulos inferiores, con atelectasia de mayor tamaño en segmento basal posterior derecho. Persiste el nódulo de 5 mm en el segmento apicoposterior (imagen 95) del LSI y el nódulo subpleural lingular superior de 6 mm (imagen 161), sin cambios. Pequeño nódulo de 3 mm en segmento apical del lóbulo superior derecho (imagen 112), sin cambios. No han aparecido nuevos nódulos mayores de 5 mm. No se observa derrame pleural. Pericardio sin alteraciones. Corazón de tamaño normal. Grandes vasos mediastínicos de calibre conservado. Catéter venoso central con extremo distal en aurícula derecha. No se han agregado adenopatías mediastínicas ni axilares. Linfonodos retrocrurales de hasta 5 mm. Esqueleto torácico sin lesiones de aspecto infiltrativo evidentes. Leves cambios degenerativos en columna dorsolumbar.
Impresión: Nódulos pulmonares bilaterales estables. Atelectasias en ambos lóbulos inferiores, mayor a derecha.